TC de tórax
Descripción de hallazgos: Árbol traqueo-bronquial principal permeable. Pulmones adecuadamente insuflados, no se observa imágenes de condensación. Opacidad nodular de 5 mm en la base hemitórax izquierdo (imagen 267). Superficies pleurales y pericardio sin alteraciones. Corazón de tamaño normal. Grandes vasos mediastínicos de trayecto y calibre normales. No se observan linfonodos mediastínicos aumentados de tamaño. Linfonodo cervical inferior izquierdo de 8 mm. Ganglio axilar derecho de 10 mm. Esqueleto torácico sin lesiones traumáticas ni infiltrativas evidentes.
Impresión: Linfonodos cervical inferior izquierdo y axilar derecho levemente aumentados de tamaño. Opacidad nodular basal izquierda inespecífica.